Informe de TC de tórax

Descripción de hallazgos:
Árbol traqueo-bronquial principal permeable. Opacidades en vidrio esmerilado bilaterales, de distribución parcheada, asociadas a opacidades reticulares subpleurales, de predominio a derecha y en los segmentos basales, con aisladas bronquiolectasias por tracción y algunas osificaciones dendritiformes bibasales, de similar cuantía que en estudio previo. No se observa panalización. No se observa focos de condensación ni nódulos pulmonares de aspecto sospechoso. No se observa derrame pleural. Corazón de tamaño normal, no se observa derrame pericárdico. Grandes vasos mediastínicos de calibre normal, permeables. Placas de ateroma parietales aórticas y en troncos supraaórticos. No se observa linfonodos mediastínicos aumentados de tamaño. Esqueleto torácico sin evidencia lesiones óseas destructivas ni infiltrativas. Pequeños nódulos hipodensos tiroideos.

Impresión:
Examen sin evidencia de diseminación torácica de primario conocido. Enfermedad pulmonar difusa con vidrio esmerilado y retículo, de patrón indeterminado, estable. Ateromatosis cálcica aórtica.